Tomografía computada de tórax

Hallazgos:
Vía aérea principal permeable. Engrosamiento difuso de las paredes bronquiales. No se observa focos de condensación. No se identifica nódulos pulmonares mayores de 5 mm. No se observa derrame pleural. El tronco arterial pulmonar es de calibre normal, permeable. Aorta torácica de calibre conservado. No se visualiza la vena yugular interna derecha. Corazón de tamaño normal. No se observa derrame pericárdico. Linfonodos mediastínicos menores de 10 mm. Esqueleto torácico sin lesiones destructivas. Reservorio de quimioterapia en región pectoral izquierda con catéter con extremo distal en vena cava superior. Nódulo con densidad tejido adiposo bien delimitado en el plano muscular de la pared torácica posterolateral derecha de 63 mm.

Impresión:
Sin evidencia de diseminación secundaria. Signos de trombosis venosa crónica yugular derecha. Nódulo de estirpe lipomatosa de la pared torácica derecha, posiblemente lipoma.